TC de tórax

Hallazgos:
Aorta torácica de calibre y trayecto conservados en todos sus segmentos. No se observa flap de disección ni hematoma intramural. Tronco de la arteria pulmonar de 22 mm de diámetro. Aumento de volumen y densidad del tejido adiposo y de los planos musculares de las regiones cervical inferior, supraclavicular, axilar y pectoral izquierdas, con líquido laminar y burbujas de gas en las partes blandas supraclaviculares. Estos cambios se extienden hacia el mediastino, que presenta aumento de atenuación del tejido adiposo y líquido laminar hasta aproximadamente el nivel de la carina. No se observa colecciones mediastínicas. Falta de opacificación y de definición parietal de la vena subclavia izquierda desde su tercio medio, donde presenta una deformidad sacular, posiblemente pseudoaneurismática de 15mm. Tampoco hay representación de la vena axilar izquierda. El tronco venoso braquiocefálico izquierdo y la vena yugular interna izquierda no presentan lesiones por este método. Elemento metálico (bala), en las partes blandas de la región submaxilar izquierda, que mide 5 mm. Corazón de tamaño normal. No se observa derrame pericárdico. Linfonodos mediastínicos de tamaño normal. Leve derrame pleural izquierdo, con aparente nivel hiperdenso. No se observa neumotórax. Árbol traqueo-bronquial principal permeable. Pequeño broncolito subsegmentario ápico-posterior del lóbulo superior izquierdo. Engrosamiento de paredes bronquiales. Pulmones sin imágenes de condensación. Imagen quística de base pleural en el segmento superior del lóbulo inferior derecho, de 11mm, posiblemente enfisematosa. Atelectasias subsegmentarias bibasales mayor a izquierda. Esqueleto torácico sin lesiones. En cortes superiores de abdomen, se identifica lesión hipodensa hepática VIII, de 5mm, muy pequeña para ser caracterizada en este estudio.

Impresión diagnóstica:
Hallazgos compatibles con lesión vascular venosa subclavia izquierda, con posible pseudoaneurisma del tercio medio y trombosis distal. Hematoma de partes blandas cervical inferior, supraclavicular y pectoral izquierdo, con extensión al mediastino. Leve derrame pleural izquierdo, posiblemente hemático.